Tomografía computada de tórax

Hallazgos:
Árbol tráqueo-bronquial principal permeable. Grandes vasos mediastínicos de trayecto y calibre normal. Placas de ateroma calcificadas en aorta. Pulmones bien insuflados, sin imágenes de condensación. En ápice izquierdo se observa un pequeño quiste enfisematoso. Bandas atelectásicas bibasales. Nódulo en el segmento anterior del LID, de 3 mm. Nódulo en el segmento superior del LID, de 3 mm. Nódulo subpleural ubicado en el segmento superior del LII, de 3 mm. Nódulo subpleural en el segmento posterior del LSD, de 3 mm. Los nódulos descritos han permanecido estables. No se observa derrame pleural. Linfonodos mediastínicos de 7 mm en ubicación paratraqueal derecha alta y baja, estables. Corazón de tamaño normal. Marcados cambios degenerativos en columna dorsal.

Impresión:
Nódulos pulmonares de naturaleza indeterminada, estables. Bandas atelectásicas bibasales. Ateromatosis calcica de la aorta.